Antecedentes clínicos:
Neoplasia de vejiga. Etapificación.

Hallazgos:
Tráquea y bronquios permeables. No se observan focos de condensación. Nódulo de 3 mm en el lóbulo superior izquierdo (imagen 70) Pequeña opacidad nodular subpleural en el lóbulo inferior izquierdo de 5 mm (imagen 224). Quistes enfisematoso de 13 mm en el lóbulo inferior derecho. Enfisema pulmonar de predominio centrolobulillar mayor en las regiones superiores. Leve aumento atenuación en vidrio esmerilado de retículo de predominio basal. No se observan bronquiectasias por tracción ni panalización. Aorta torácica y arteria pulmonar de calibre conservado. Placas de calcio en la pared aórtica y arterias coronarias. Corazón con prominencia de las del VI. No se observan adenopatías mediastínicas o hiliares. Tiroides de estructura heterogénea. No se observan lesiones óseas destructivas o infiltrativas. Quiste renal izquierdo y pequeños nódulos corticales renales derechos que puede corresponder a quistes con contenido denso.

Impresión diagnóstica:
Pequeño nódulo pulmonar superior izquierdo y opacidad nodular periférica basal izquierda, inespecífica. Enfisema pulmonar. Signos de enfermedad pulmonar intersticial asociada al tabaco. Aterosclerosis aórtica y coronaria.